TOMOGRAFÍA COMPUTADA DE TÓRAX

DESCRIPCIÓN DE HALLAZGOS:
Árbol traqueo-bronquial principal permeable. Pulmones adecuadamente insuflados, no se observan imágenes de condensación ni nódulos. Pequeñas bandas atelectásicas subsegmentarias basales izquierdas. Superficies pleurales y pericardio sin alteraciones. Corazón de tamaño normal. Grandes vasos mediastínicos de trayecto y calibre normales. No se observan linfonodos mediastínicos aumentados de tamaño. Glándula tiroides aumentada difusamente de tamaño, con extensión hacia la región mediastínica anterior. Presenta aumento de tamaño a expensas del lóbulo tiroídeo izquierdo, donde se observan múltiples imágenes nodulares, algunas de ellas con calcificaciones periféricas. Pequeña hernia diafragmática posterior izquierda con contenido adiposo.

IMPRESIÓN:
Bocio multinodular con extensión endotorácica. Pequeñas bandas atelectásicas subsegmentarias basales izquierdas.